Descripción de hallazgos: Tráquea y bronquios principales permeables. Nódulo paracisural derecho, con bordes poligonales, de 5 mm sin cambios, con aspecto de linfonodo intrapulmonar (Imagen 236). No se observan focos de condensación ni otros nódulos pulmonares. No se identifica derrame pleural ni pericárdico. Corazón de tamaño normal. Grandes vasos mediastínicos permeables y de diámetro conservado. Ateromatosis aórtica y coronaria. Reservorio de quimioterapia ubicado en el plano celular subcutáneo pectoral derecho, con extremo distal en el atrio derecho. No se observan linfonodos mediastínicos mayores a 10 mm. Lesión hipodensa de bordes escleróticos de 7 mm localizada en el cuerpo vertebral de D5, de similares características que en estudio anterior, de aspecto no agresivo. Tornillo en cabeza humeral derecha.
Impresión: Examen sin evidencias de diseminación torácica. Ateromatosis aortocoronaria.